TOMOGRAFÍA COMPUTADA DE TÓRAX

DESCRIPCIÓN DE HALLAZGOS:
Árbol traqueo-bronquial permeable. Pulmones adecuadamente insuflados, sin imágenes de condensación ni nódulos. Derrame pleural laminar a izquierda. Pericardio sin alteraciones. Corazón de tamaño normal. Grandes vasos mediastínicos de trayecto y calibre normales. El tronco de la arteria pulmonar mide 21 mm. Pequeñas placas ateromatosas calcificadas en arco aórtico. No se observan linfonodos mediastínicos aumentados de tamaño. Esqueleto torácico sin lesiones de aspecto agresivo.

IMPRESIÓN DIAGNÓSTICA:
Examen sin evidencias de diseminación intratorácica.